Informe de TC de tórax

Descripción de hallazgos:
Árbol traqueo-bronquial principal permeable, con engrosamiento de pared bronquial. Pulmones hipoinsuflados, sin imágenes de condensación. Se observan áreas de vidrio esmerilado en zonas dependientes posiblemente por hipoinsuflación. Nódulo de 6 mm en el lóbulo medio (imagen 156). Superficies pleurales y pericardio sin alteraciones. Corazón de tamaño aumentado Grandes vasos mediastínicos de trayecto y calibre normales. Ateromatosis en el arco aórtico, vasos supraaórticos y aorta descendente. No se observan linfonodos mediastínicos aumentados de tamaño. Esqueleto torácico sin lesiones traumáticas ni infiltrativas evidentes.

Impresión:
Engrosamiento la pared bronquial. Signos de hipoinsuflación. No se identifican focos de condensación. Nódulo en el lóbulo medio, indeterminado. Corazón de tamaño aumentado. Ateromatosis aórtica.